TC DE TÓRAX

HALLAZGOS:
Vía aérea principal permeable. Tubo traqueal a 25 mm de la carina. Moderado a severo neumotórax derecho, con discreta desviación de las estructuras de la línea media hacia la izquierda. Atelectasia parcial de los lóbulos inferiores. No se observa condensaciones. Leve derrame pleural bilateral. Grandes vasos del mediastino permeables. Placas de ateroma parcialmente calcificadas en la aorta. Corazón de tamaño normal. No se observa trombos intracavitarios. No se observa derrame pericárdico. No se identifica adenopatías. Catéter de diálisis yugular izquierdo con extremo distal en vena innominada. Otro catéter yugular derecho con extremo distal en vena cava superior. Sonda enteral avanzada a estómago. Tubos de drenaje pleurales bilaterales subxifoideos, el derecho con extremo distal en la región medio apical y anterior del espacio pleural y el izquierdo posterosuperior. Alambres de esternotomía continuos. No se observa lesiones óseas destructivas. Líquido laminar en mediastino anterior y algunas burbujas de gas, en contexto postquirúrgico. No se observa colecciones. Signos de edema del tejido adiposo subcutáneo de la región preesternal.

IMPRESIÓN DIAGNÓSTICA:
Severo neumotórax derecho. Leve derrame pleural bilateral. Atelectasias bibasales. Ateromatosis aórtica.